TOMOGRAFÍA COMPUTADA DE TÓRAX

DESCRIPCIÓN DE HALLAZGOS:
Marcado artefacto de movimiento respiratorio, que degrada la calidad del estudio. Vía aérea principal permeable. No se observan focos de condensación ni nódulos pulmonares sospechosos. Atelectasias bibasales. No se observa derrame pleural. Grandes vasos mediastínicos y corazón sin cambios significativos. Calcificaciones parietales en aorta y arterias coronarias. Algunos linfonodos mediastínicos y axilares de hasta 10 mm. Linfonodo hiliar derecho de 13 mm. Sonda enteral avanzada a abdomen. Persiste imagen erosiva de límites escleróticos en el cuerpo vertebral T12 sin cambios significativos.

IMPRESIÓN:
Linfonodos mediastínicos e hiliares de leve menor tamaño que en examen previo. Ateromatosis aortocoronaria.